DESCRIPCIÓN DE HALLAZGOS:
Vía aérea central permeable. Bronquiectasias cilíndricas en lóbulos inferiores, lóbulo medio y língula, sin cambios significativos. Ascenso del hemidiafragma derecho. No se observa imágenes de condensación. Discreto mayor tamaño de las bandas atelectásicas bibasales y en língula. Persisten de similar tamaño los nódulos en control. El nódulo sólido en el segmento anterior de lóbulo superior derecho (imagen 101) mide 14 mm y el nódulo en el segmento superior de la língula (imagen 134) mide 4 mm. No han aparecido nuevos nódulos. Derrame pleural marginal derecho. Corazón de tamaño normal. Grandes vasos mediastínicos de trayecto calibre normales. Leve ateromatosis mixta del arco aórtico y aorta descendente. Adenopatía prevascular de 7 mm, sin cambios. Acuñamiento de los cuerpos vertebrales D5, D7 y D9, con aumento de la cifosis dorsal, no presente en estudio previo. Resto sin cambios significativos.

IMPRESIÓN DIAGNÓSTICA:
Nódulos pulmonares estables. Derrame pleural marginal derecho. Fractura por aplastamiento de cuerpos vertebrales dorsales. Resto del estudio sin cambios significativos.